TC de tórax

Hallazgos:
Vía aérea principal permeable. Persisten cambios pulmonares derechos post quirúrgicos. Se ha resuelto foco de condensación peribroncovascular del segmento basal posterior del lóbulo inferior izquierdo, quedando sólo tenue opacidad en vidrio esmerilado. Aumento de tamaño del nódulo sólido lobulado del segmento basal lateral del lóbulo inferior izquierdo actualmente mide 14 mm (imagen 197), en estudio anterior medía 12 mm. Los otros pequeños nódulos bilaterales también muestran leve aumento de tamaño, de 1 a 2 mm, como ejemplo, un nódulo del segmento basal posterior del lóbulo inferior derecho que medía 4 mm mide 6 mm (imagen 188). No han aparecido otros nódulos. No se identifica derrame pleural. Corazón de tamaño normal. Grandes vasos mediastínicos de calibre normal. Ateromatosis aórtica. Variante anatómica de arteria subclavia derecha aberrante. No se observa linfonodos mediastínicos mayores a 10 mm de diámetro. Esqueleto torácico sin lesiones traumáticas ni agresivas. Reservorio de quimioterapia pectoral derecho, con extremo distal del catéter en la vena cava superior.

Impresión diagnóstica:
Aumento de tamaño de nódulo del lóbulo inferior izquierdo y discreto aumento de tamaño de los otros pequeños nódulos pulmonares bilaterales. Resolución de foco de condensación en lóbulo inferior izquierdo. Resto de estudio sin cambios significativos.